Hallazgos:
Árbol traqueo-bronquial principal permeable. No se observa imágenes de condensación ni nódulos sospechosos. Nódulo calcificado de 6 mm en el segmento superior del LID, benigno. Pequeñas nódulos centrolobulillares mal definidos de predominio el lóbulos superiores asociado a pequeños focos de vidrio esmerilado aislados, posiblemente bronquiolitis respiratoria en relación con hábito tabáquico. Opacidad nodular focal de 10 mm peribroncovascular constituida por pequeños quistes de hasta 3 mm y tenue vidrio esmerilado en segmento superior del LID. Enfisema pulmonar de predominio centrolobulillar moderado. Superficies pleurales y pericardio sin alteraciones. Engrosamientos pleuropulmonares apicales bilaterales. Corazón de tamaño normal. Grandes vasos mediastínicos de trayecto y calibre normales. Placas de ateroma calcificadas de la aorta y de los vasos supraaórticos. No se observa linfonodos aumentados de tamaño, algunos calcificados en hilio derecho. No se observa lesiones óseas destructivas.

Impresión:
Enfisema pulmonar moderado. Ateromatosis aórtica. Opacidad nodular focal con pequeños quistes en segmento superior del LID. Se sugiere controlar en 6-12 meses.